TOMOGRAFÍA COMPUTADA DE TÓRAX
HALLAZGOS: Examen limitado por artefacto de movimiento respiratorio. Examen técnicamente adecuado, con buena opacificación de la arteria pulmonar y sus ramas. No se observan defectos de llene en el árbol arterial pulmonar compatibles con trombos. Tronco de la arteria pulmonar de 27 mm de diámetro. Cámaras cardiacas de tamaño conservado, con relación VD/VI < 1. Corazón aumentado de tamaño, a expensas de las aurículas. Clips quirúrgicos de aspecto izquierdo de mediastino. Prótesis valvular aórtica. Grandes vasos mediastínicos sin alteraciones. No se observan linfonodos mediastínicos aumentados de tamaño. No se observa derrame pleural ni pericárdico. Árbol traqueo-bronquial principal permeable. Pulmones adecuadamente insuflados, sin imágenes de condensación ni nódulos mayores a 6 mm. Bandas atelectásicas subsegmentarias en ambas bases pulmonares, predominio izquierdo. Quiste de contenido aéreo en lóbulo medio de 20 mm. Esqueleto torácico sin lesiones. Alambres de esternotomía esternotomía. Cambios degenerativos en columna dorsal. En la aorta abdominal se observa parcialmente un stent. Hernia hiatal de 46 mm, sin signos de complicación.
IMPRESIÓN: Examen negativo para TEP. Cardiomegalia. Quiste pulmonar de contenido aéreo en lóbulo medio. Hernia hiatal, sin signos complicación.